TOMOGRAFÍA COMPUTADA DE TÓRAX
HALLAZGOS: Examen técnicamente adecuado, con buena opacificación de la arteria pulmonar y sus ramas. No se observa defectos de llene sugerentes de trombos. Tronco de la arteria pulmonar mide 26 mm. Grandes vasos mediastínicos de calibre normal. Placas de ateroma mixtas en arco aórtico. Cámaras cardíacas de tamaño conservado, con relación VD/VI < a 1. No se observa derrame pericárdico. Calcificaciones coronarias y en el plano valvular aórtico. Adenopatía paratraqueal superior derecha, subcarinales e hiliares bilaterales de hasta 14 mm. Pequeña hernia hiatal. Derrame pleural laminar bilateral. Vía aérea central permeable. Escasas secreciones en tráquea superior. Opacidades en vidrio esmerilado de predominio peribroncovascular que compromete todos los lóbulos pulmonares, asociada a focos de condensación parcheados predominantemente periféricos subpleurales, algunos con discretas dilataciones bronquiolares, que comprometen en mayor medida lóbulos inferiores y LSD. No se observa lesiones óseas de aspecto agresivo. Pequeña calcificación de 4 mm en el bacinete vesicular.
IMPRESIÓN DIAGNÓSTICA: Sin evidencia de tromboembolismo pulmonar. Hallazgos pulmonares altamente sugerentes de neumonía por COVID-19. Adenopatías hiliares y mediastínicas, de aspecto reactivo. Derrame pleural laminar bilateral. Ateromatosis aortocoronaria y calcificaciones en plano valvular aórtico. Colecistolitiasis.